Descripción de hallazgos: Se observa un catéter de hemodiálisis en la región yugular con relación parcial con las estructuras vasculares, lo que se asocia a aumento de atenuación del mediastínico, posiblemente por sangre y escasa cantidad de gas, lo que sugiere una posición extra-vascular. Corazón aumentado de tamaño. Grandes vasos mediastínicos de trayecto y calibre normal. Calcificaciones en relación a la vena cava superior. Placas de calcio en la pared aórtica. Traquea y bronquios permeables, de calibre normal. Aumento de atenuación en vidrio esmerilado en el parénquima pulmonar de engrosamiento de septos interlobulillares que impresiona en el contexto de edema. Leve derrame pleural izquierdo. Foco de condensación y aumento de atenuación en vidrio esmerilado en la base del hemitórax izquierdo. Aumento difuso de la densidad de la estructura ósea. Lesión lítica expansiva en la tercera costilla derecha, de 3.5 x 2.5 cm.
Impresión diagnóstica: Catéter de hemodiálisis con trayecto mediastínico extra-vascular. Leve cantidad de gas y sangramiento en el mediastino. Cardiomegalia. Foco de condensación en el lóbulo inferior izquierdo y leve derrame pleural. Se sugiere descartar tromboembolismo si clínicamente se justifica. Signos de hiperparatiroidismo secundario. Lesión lítica costal derecha, que puede corresponder a un tumor pardo.